Tomografía computada de tórax
Descripción de hallazgos: Árbol traqueo bronquial principal permeable. No se observa focos de condensación pulmonar. Bandas atelectásicas subsegmentarias en ambos lóbulos inferiores. Adenopatías paratraqueales superiores e inferiores derechas , la mayor de ellas de aproximadamente 16 mm de diámetro. También se observan pequeñas adenopatías en el hilio derecho, la mayor de ellas alcanzando un diámetro de aproximadamente 13 mm. Las estructuras vasculares mediastínicas no presentan alteraciones. Cámaras cardíacas de tamaño normal. No se observa derrame pleural.
Impresión: Adenopatias mediastinicas e hiliares derechas.